Informe de TC de tórax
Antecedentes: TVP.
Hallazgos: En el territorio vascular pulmonar no se observan defectos de llene que sugieran trombos. El tronco de la arteria pulmonar de calibre conservado. Corazón normal, sin signos de sobrecarga derecha. Aorta de trayecto y calibre conservado. Vía aérea permeable. Parénquima sin focos de condensación o nódulos mayores de 5 mm. Banda atelectásicas subsegmentarias en el lóbulo inferior izquierdo. No se observa derrame pleural.
Impresión diagnóstica: Examen sin evidencia de tromboembolismo pulmonar.